Informe de TC de tórax

Hallazgos:
Se logra adecuado contraste a nivel de arteria pulmonar y ramas segmentarias. No se observan defectos de llene sugerentes de trombos. Arteria pulmonar a nivel de la bifurcación de calibre normal. Cámaras cardiacas de tamaño normal, sin desviación de septo y con relación VD/VI menor a 1. Tubo traqueal a 58 mm de la carina. Grandes vasos mediastínicos de trayecto y calibre normal. Ateromatosis cálcica aortocoronaria y de troncos supraaórticos. Catéter venoso central yugular izquierdo con extremo en la vena cava superior. No se identifica focos de condensación ni nódulos mayores de 5 mm. Atelectasias subsegmentarias bibasales. Mínimo derrame pleural derecho. Linfonodos mediastínicos de tamaño normal. Sonda de alimentación cursando por el esófago. Fractura del segundo arco costal anterior izquierdo.

Impresión:
Examen negativo para tromboembolismo pulmonar. Mínimo derrame pleural derecho. Ateromatosis cálcica aortocoronaria y de troncos supraaórticos.